TC de tórax
Hallazgos: Tráquea y bronquios principales permeables. Persiste pequeña impactación mucosa periférica en el lóbulo superior izquierdo Pequeño nódulo en vidrio esmerilado de 5 mm de diámetro en el segmento apicoposterior del LSI, sin cambios (imagen 100). Pequeños nódulos solidos en el LSD de caracter inespecifico, de 3 mm. sin cambios. Pleura y pericardio sin alteraciones. Grandes vasos mediastínicos de calibre y trayecto normal. Ateromatosis aórtica y de vasos supraaórticos. Corazón de tamaño normal. Calcificaciones coronarias. No se observan linfonodos mediastínicos ni hiliares aumentados de tamaño. Calcificaciones mamarias bilaterales, sin cambios. Tiroides de tamaño normal, con una pequeña calcificación en su lóbulo izquierdo. Esqueleto torácico sin lesiones óseas de aspecto agresivo. Reservorio de quimioterapia pectoral derecho con extremo distal en vena cava superior.
Impresión: Sin evidencias de diseminación secundaria intratorácica. Ateromatosis aortocoronaria, sin variaciones.